Informe de TC de tórax

Descripción de hallazgos:
Tráquea y bronquios principales permeables. Pequeño traqueocele derecho. Focos de engrosamiento pleuro pulmonar bilateral con bronquiolectasias por tracción de distribución predominante en lóbulos superiores, sin cambios. Escasas zonas de reticulo intralobulillar subpleural y bronquiolectasias por tracción en lóbulos inferiores sin cambios . No se observa panalización. Corazón de tamaño normal. Calcificaciones coronarias. Pericardio fino. Grandes vasos mediastínicos de trayecto y calibre normales. Linfonodos mediastínicos sin cambios.

Impresión:
Hallazgos compatibles con fibroelastosis pulmonar y enfermedad pulmonar fibrosante con patrón indeterminado, estable con respecto a examen previo. Ateromatosis coronaria.